Informe de TC de tórax

Hallazgos:
Aorta torácica de calibre y trayecto conservados en todos sus segmentos. Presenta placas ateromatosas parcialmente calcificadas, más evidentes a nivel del arco. Placa de superficie irregular en el aspecto lateral izquierdo del arco aórtico.. No se identifican áreas de estenosis, dilataciones aneurismáticas ni flaps de disección. Tronco de la arteria pulmonar de 28 mm de diámetro. Corazón de tamaño aumentado a expensas de cavidades izquierdas. Linfonodos mediastínicos de tamaño normal. Superficies pleurales y pericardio sin alteraciones. Árbol traqueo-bronquial principal permeable. Pulmones adecuadamente insuflados, sin imágenes de condensación ni nódulos sospechosos. Discreto retículo periférico de predominio en segmentos posteriores, que puesto en contexto de hipoinsuflación de decúbito Esqueleto torácico sin evidencia de lesiones destructivas. Cambios degenerativos más evidentes en la unión dorsolumbar.

Impresión diagnóstica:
Examen sin evidencias de disección aórtica. Ateromatosis aórtica.